Informe de TC de tórax

Descripción de hallazgos:
Se observa un defecto de llene en la rama interlobar izquierda con extensión a las lobares lingular e inferior. El tronco de la arteria pulmonar presenta un calibre conservado, de 23 mm previo a su bifurcación. Aorta de trayecto y calibre habitual. Corazón de adecuado tamaño. No se observan linfonodos aumentados de tamaño. Árbol traqueobronquial principal permeable. Fenómenos hipoventilatorios en ambas bases pulmonares en su aspecto posterior. Se observa una fractura mínimamente desplazada en aspecto posterior de la sexta costilla derecha.

Impresión:
Tromboembolismo pulmonar agudo de la rama interlobar izquierda con extensión a las lobares lingular e inferior, sin signos de sobrecarga del ventrículo derecho. Fractura de aspecto posterior de la sexta costilla derecha.